Descripción de hallazgos: Árbol traqueo-bronquial principal permeable. Nódulo solido de 4 mm en el segmento anterior del lóbulo superior derecho (Imagen 94). Nódulo subsólido de 7 mm en el segmento anterior de lóbulo superior derecho (imagen 111). No se observa imágenes de condensación. Superficies pleurales y pericardio sin alteraciones. Corazón de tamaño normal. Calcificaciones de los vasos coronarios y aórticas, estas últimas comprometen la aorta descendente; no se observa placas significativas en la raíz aórtica ni en la aorta ascendente. Grandes vasos mediastínicos de trayecto y calibre normales. No se observa linfonodos mediastínicos o hiliares mayor de 10 mm. Esqueleto torácico sin lesiones traumáticas ni infiltrativas
Impresión: Pequeños nódulos pulmonares del lóbulo superior derecho, uno de ellos subsólido, de naturaleza indeterminada. Se sugiere controlar en 6 - 12 meses. Ateromatosis aortocoronaria.